Hallazgos:
Se logra adecuado contraste a nivel de arteria pulmonar y ramas segmentarias. No se observa defectos de llene sugerentes de trombos. Arteria pulmonar de calibre normal a nivel de la bifurcación (25 mm) Cámaras cardiacas de tamaño normal, sin desviación septal y con relación VD/VI menor a 1. Calcificaciones en planos valvulares. Grandes vasos mediastínicos de trayecto y calibre normal. Placas de ateroma calcificadas en aorta torácica y emergencia de troncos supraaórticos. No se observa linfonodos mediastínicos aumentados de tamaño. Árbol tráqueo-bronquial principal permeable. Pulmones bien insuflados, sin imágenes de condensación. Banda atelectásica basal derecha. No se observa derrame pleural ni neumotórax. Incidentalmente se identifica hernia hiatal, imágenes quísticas hepáticas y renales además de dilatación de la via biliar, de hasta 10 mm.

Impresión:
Examen sin evidencias de tromboembolismo pulmonar. Atelectasia basal derecha. Ateromatosis calcica de aorta torácica. Leve dilatación de la vía biliar.